Descripción de hallazgos:
Árbol traqueo-bronquial principal permeable. Nódulo sólido de 8 mm en el segmento basal lateral del lóbulo inferior derecho (imagen 139), sin cambios. No se observan otros nódulos ni imágenes de condensación. Superficies pleurales y pericardio sin alteraciones. Corazón de tamaño normal. Grandes vasos mediastínicos de trayecto y calibre normales. Reservorio de quimioterapia en el plano subcutáneo de la región infraclavicular izquierda, con catéter con extremo distal en vena cava superior. Las adenopatías descritas a nivel cervical inferior y paratraqueales inferiores derechas han disminuido de tamaño. En el presente control no se observan linfonodos mayores a 10 mm. Esqueleto torácico sin lesiones traumáticas ni infiltrativas evidentes.

Impresión:
Nódulo sólido en el lóbulo inferior derecho, sin cambios respecto a estudio previo. Disminución significativa de tamaño de las adenopatías cervicales y mediastínicas descritas previamente.